TC DE TÓRAX
Antecedentes. S
IMPRESIÓN: Hallazgos. Vía aérea principal permeable, con abundantes secreciones en el lumen de la tráquea proximal. Ha disminuido el derrame pleural bilateral, siendo moderado a izquierda. Atelectasia parcial del lóbulo inferior izquierdo y atelectasias subsegmentarias basales derechas. Se ha resuelto el neumotórax izquierdo y el derrame pleural derecho. No han aparecido focos de condensación. Imagen hipodensa en la vena innominada, en relación a trayecto antiguo de catéter, que puede corresponder a trombo. Restantes vasos mediastínicos sin cambios. Corazón de tamaño conservado. Leve cantidad de líquido pericárdico. Catéter central derecho con extremo distal en vena cava superior. Sonda enteral avanzada a abdomen. No se observaron adenopatías. Resto del estudio sin nuevos hallazgos de relevancia que consignar.